TC de tórax
Hallazgos: Arbol traqueobronquial principal permeable. No se observan imágenes de condensación. Se observa nódulos pulmonares basales izquierdos que han disminuido de tamaño respecto a examen previo, actualmente de 3 mm de diámetro con un tenue halo en vidrio esmerilado, que impresiona en regresión. Pequeño enfisema paraseptal a nivel de ambos ápices, sin cambios respecto a exámenes previos. Vasos mediastínicos de calibre y trayecto conservado. No se observan linfonodos aumentados de tamaño. Corazón de tamaño normal. Superficies pleurales y pericárdicas sin alteraciones. No se observa derrame pleural. Esqueleto torácico sin lesiones. Nódulo tiroideo izquierdo sin cambios respecto a examen previo.
Impresión diagnóstica: Aspergilosis invasiva con significativa disminución de las lesiones parenquimatosas descritas previamente.